DESCRIPCIÓN DE HALLAZGOS:
Árbol tráqueo-bronquial principal permeable. Grandes vasos mediastínicos de trayecto y calibre normal. Numerosos nódulos pulmonares, algunos de ellos parcialmente calcificados, de predominio en lóbulos superiores y segmentos apicales de los lóbulos inferiores, el mayor de 1.4 cms en el segmento apical del lo lóbulos inferiores izquierdo. Densidad plana de aspecto cicatricial en el segmento superior del lobulo inferior derecho. Áreas focales de imágenes de “árbol en brote” agrupadas, de predominio en los lóbulos superiores y medio, compatibles con bronquiolitis infecciosa. Escasas imágenes de enfisema centrolobulillar. Bronquiectacias cilindricas en ambos lobulos inferiores. Bronquiolito en un bronquio subsegmentario apicoposterior izquierdo. Bandas atelectasicas bibasales. No se observa linfonodos mediastínicos aumentados de tamaño. Corazón de tamaño normal. Aorta elongada, con calcificaciones parietales A nivel de del cuerpo vertebral de T8 se visualiza una imagen hipodensa , redondeada, que no destruye la cortical En los cortes abdominales superiores se visualizan múltiples quistes hepáticos y quiste de 8 cms en riñon izquierdo

IMPRESIÓN DIAGNÓSTICA:
Los hallazgos descritos son compatibles con proceso infeccioso, dentro de los diagnósticos diferenciales considerar TBC como primera posibilidad. No hay evidencias sugerentes de desorden linfoproliferativo.